TC de tórax

Descripción de hallazgos:
Se logra adecuado contraste a nivel de arteria pulmonar y ramas segmentarias. Defecto de llene sugerente de trombos en relación a arteria para el segmento posterior basal del lóbulo inferior izquierdo. Arteria pulmonar a nivel de la bifurcación de calibre normal, mide 21 mm. Cámaras cardiacas de tamaño normal, sin desviación de septo y con relación VD/VI menor a 1. No se observa derrame pericárdico. Grandes vasos mediastínicos de trayecto y calibre normal. Árbol tráqueo-bronquial principal permeable. Pulmones regularmente insuflados. Opacidad mal definida en el segmento apical del LSD, asociado a área de atenuación en vidrio esmerilado. Pequeño foco de condensación en segmento basal posterior izquierdo, de menor cuantía que estudio previo (Oct 2012), de forma triangular , de base pleural, sugerente de infarto pulmonar. Leve derrame pleural bilateral. No se observa linfonodos mediastínicos aumentados de tamaño.

Impresión diagnóstica:
Tromboembolismo pulmonar segmentario izquierdo, asociado a foco de condensación basal posterior izquierda, sugerente de infarto pulmonar. Opacidad pulmonar apical derecha, inespecífica.